Tomografía computada de tórax

Hallazgos:
Se corrobora los signos sugerentes de congestión pulmonar descritos en radiografía simple, caracterizados por aumento de grosor del iintersticio axial peribroncovascular y del intersticio periférico. Se observa además opacidades difusas en vidrio esmerilado en ambos campos pulmonares, lo que puede estar dado en parte por edema intersticial o relleno alveolar parcial y parcialmente por hipoinsuflación pulmonar (el paciente no es capaz de mantenerse en apnea inspiratoria). El árbol tráqueo bronquial principal se observa permeable. Se observa derrame pleural laminar a derecha. Cámaras cardíacas aumentadas de tamaño. No se observa derrame pericárdico. No se observa foco de condensación. Ateromatosis cálcica de la aorta y de arterias coronarias.

Impresión:
Ateromatosis cálcica aortica y coronaria.